INFORME DE TC DE TÓRAX
HALLAZGOS: Examen poco inspirado y con artefactos de movimiento los que deterioran la calidad imagen. Tubo endotraqueal con extremo distal situado a 37 mm de la carina. Pulmones hipoinsuflados, presenta imágenes de condensación - atelectasia en los segmentos basales de ambos lóbulos inferiores. Atelectasias en segmentos basales posteriores de ambos lóbulos superiores. No se identifican nódulos pulmonares mayores de 5 mm. Corazón de tamaño normal. No se observa derrame pericárdico. Calcificaciones en vasos coronarios. Grandes vasos mediastínicos de calibre conservado. Tronco de la arteria pulmonar de 29 mm. Algunas calcificaciones en el arco aórtico. No identifico adenopatías hiliares, mediastínicas ni axilares. Esqueleto óseo torácico sin lesiones traumáticas evidentes. En las imágenes disponibles de abdomen se identifica vesícula biliar distendida, con nivel liquido - denso en su interior que podría corresponder a excreción vicariante del medio de contraste antiguo.
IMPRESIÓN: Imágenes de condensación atelectasia en bases pulmonares. Ateromatosis coronaria y aórtica.